Tomografía computada de tórax

Hallazgos:
Vía aérea principal permeable. Tubo traqueal en posición baja, a 13 mm de la carina. Persiste extenso compromiso alveolar multifocal, sin embargo, se observa discreta disminución de su extensión, principalmente en los lóbulos superiores. Atelectasia completa del lóbulo inferior izquierdo y de gran parte del lóbulo inferior derecho, no evidentes en examen previo. Derrame pleural bilateral moderado, de menor cuantía en estudio previo, sin signos de complicación. No se observa neumotórax. Aumento de calibre del tronco arteria pulmonar hasta 33 mm. Restantes vasos del mediastino calibre conservado. Pequeña imagen lineal hipodensa excéntrica en el lumen de la vena yugular interna derecha. Corazón de tamaño conservado. No se observa derrame pericárdico. Linfonodos mediastínicos de tamaño normal. Catéter reservorio con extremo distal en aurícula derecha. Dos catéteres centrales izquierdos con extremo distal en vena cava superior. Se observa dos sondas enterales, con extremo distal avanzado a abdomen, sin embargo, la de menor calibre presenta un loop en el tercio medio del esófago, al nivel de la carina y se devuelve hacia cefálico. Esqueleto torácico sin lesiones destructivas.

Impresión:
Compromiso alveolar multifocal, con discreta disminución. Atelectasia de los lóbulos inferiores, no evidentes en examen previo. Derrame pleural bilateral moderado. Aumento de calibre del tronco arteria pulmonar. Posible pequeño trombo en vena yugular interna derecha. Tubo traqueal en posición baja. Sonda enteral mal posicionada.